Hallazgos: Examen técnicamente adecuado, con buena opacificación de la arteria pulmonar y sus ramas. Defectos de llene endovasculares compatibles con trombos en ramas arteriales para el segmento lingular, basal anteromedial y lateral de LII, Interlobar y segmento apical de LSD. Tronco de la arteria pulmonar de 21 mm de diámetro. Relación VD/VI < 1. Ambos valores en rango normal. Grandes vasos mediastínicos sin alteraciones. No se observan linfonodos mediastínicos aumentados de tamaño. Corazón de tamaño normal. Superficies pleurales y pericardio sin alteraciones. Árbol traqueo-bronquial principal permeable. Pulmones adecuadamente insuflados, sin imágenes de condensación ni nódulos. Esqueleto torácico sin lesiones.
Impresión: Signos de tromboembolismo pulmonar bilateral sin signos de sobrecarga ventricular derecha.